TC DE TÓRAX

DESCRIPCIÓN DE HALLAZGOS:
Árbol traqueo-bronquial principal permeable. Diminución de volumen del lóbulo inferior izquierdo, con banda atelectásica en el segmento superior y atelectasia completa del segmento basal posterior, esta última secundaria a compresión del bronquio por la aorta descendente elongada. Superficies pleurales y pericárdica sin alteraciones. Corazón de tamaño normal. Leve dilatación de la aorta ascendente (39 mm). Extensa ateromatosis calcificada del arco aórtico y aorta descendente, arterias coronarias y troncos supraaórticos. Calcificaciones en el anillo valvular aórtico y mitral. No se observa linfonodos mediastínicos aumentados de tamaño. Menor densidad del esqueleto torácico, con aplastamiento de la plataforma superior de L2. Cambios degenerativos glenohumerales bilaterales. Aumento de la cifosis dorsal. Tiroides aumentada levemente de tamaño, con algunos nódulos hipodensos y gruesas calcificaciones de hasta 9 mm de espesor.

IMPRESIÓN DIAGNÓSTICA:
Ateromatosis aortocoronaria y de troncos supraaórticos. Atelectasia del segmento basal posterior del lóbulo inferior izquierdo Calcificaciones en los anillos valvulares aórtico y mitral. Bocio nodular.